TOMOGRAFÍA COMPUTADA DE TÓRAX
HALLAZGOS: Árbol traqueo-bronquial principal permeable. Focos de condensación de predominio periférico y en regiones posteriores, mayor en ambas bases pulmonares, asociados a opacidades en vidrio esmerilado y engrosamiento septal. Algunas bandas parenquimatosas paralelos a la superficie pleural. Superficies pleurales y pericardio sin alteraciones. Corazón de tamaño normal. Grandes vasos mediastínicos de trayecto y calibre normales. No se observan linfonodos mediastínicos ni axilares aumentados de tamaño. Esqueleto torácico sin lesiones infiltrativas ni traumáticas.
IMPRESIÓN: Hallazgos altamente sospechosos de neumonía por COVID-19.